Hallazgos:
Árbol tráqueo-bronquial principal permeable. Grandes vasos mediastínicos de trayecto y calibre normal. Bronquiectasias en el lóbulo superior derecho y segmento superior del lóbulo inferior derecho. Cuatro nódulos pulmonares de 8, 7, 6 y 4 mm. en el segmento superior del lóbulo inferior derecho Múltiples nódulos calcificados de aspecto benigno. Aumento de grosor de las paredes de un bronquio subsegmentario superior del lóbulo inferior derecho, con obliteracion de su lumen y atelectasia hacia distal. Nodulos centrilobulillares con configuración en árbol en brote, fundamentalmente en el segmento superior del lóbulo inferior derecho, sin cambios respecto a examen previo. No se observa derrame pleural. No se observa linfonodos mediastínicos aumentados de tamaño. Corazón de tamaño normal.

Impresión:
Nódulos pulmonares de naturaleza indeterminada, con leve disminución de tamaño respecto a examen previo. Bronquiectasias. La configuración de los nódulos centrolobulillares descritas sugiere compromiso infeccioso. Se sugiere considerar etiología TBC.